Hallazgos:
Tráquea y bronquios centrales permeables. Compromiso pulmonar difuso, caracterizado por bandas parenquimatosas, algunas opacidades reticulares y bronquioloectasias por tracción, de distribución preferente basal periférica, sin áreas de panalización ni nódulos. En el mediastino la aorta y la arteria pulmonar son de calibre normal, existe un defecto de llene, compatible con tromboembolismo parcialmente oclusivo en la bifurcación de las ramas anterior y medial del lóbulo inferior derecho, y rama basal posterior del lóbulo inferior izquierdo. También hay un defecto en la rama segmentaria lobar para el lóbulo superior derecho. Existe una imagen sugerente de un trombo a nivel de cara anterior del tracto de salida del ventrículo derecho, de aproximadamente 6 mm. Ventrículo derecho de calibre normal. Ventrículo izquierdo de calibre conservado. Corazón de tamaño normal. No observo derrame pleural ni pericárdico. El esófago torácico de características normales. No observo lesiones óseas significativas.

Impresión diagnóstica:
Tromboembolismo pulmonar bilateral, imagen sugerente de un trombo cercano al tracto de salida del ventrículo derecho, que pudiera ser mejor caracterizado con estudio de tomografía gatillada o resonancia magnética. Enfermedad pulmonar difusa con elementos de fibrosis y patrón no consistente con UIP, podría ser secundaria a enfermedad del colágeno.